Informe de TC de tórax

Hallazgos:
Tubo endotraqueal bien posicionado. Enfisema pulmonar centrolobulillar, mayor en los lóbulos superiores. Opacidades confluentes multifocales, peribroncovasculares y periféricas, en los segmentos posterior del LSD y lateral del LMD, en relación a la cisura mayor; y del segmento superior y basal posterior del LII. Cambios actínicos en el LSI, periféricos. No se observan imágenes nodulares sospechosos. Derrame pleural leve bilateral, sin engrosamiento de la pleura o signos de tabicación. Atelectasias parciales pasivas de ambos lóbulos inferiores. Tubo de drenaje pleural con ingreso en el 5º espacio intercostal derecho, con extremo hacia anterior. Neumotórax marginal derecho. Corazón de tamaño normal. Grandes vasos mediastínicos de trayecto y calibre normal. CVC en vena cava superior. Esófago sin engrosamiento ni dilatación, con sonda enteral llegando a estómago. No se observa linfonodos mediastínicos aumentados de tamaño. Enfisema de las partes blandas en la pared torácica derecha leve. Tiroides de estructura heterogénea e hipodensa. Fracturas costales izquierdas desde la segunda a la séptima costilla. Cambios quirúrgicos en la mama izquierda.

Impresión diagnóstica:
Signos de bronconeumonia, mayor a derecha. Derrame pleural leve bilateral. Neumotórax marginal derecho. Enfisema pulmonar. Secuelas actínicas en el LSI Fracturas costales izquierdas recientes.